Informe de TC de tórax

Hallazgos:
Compromiso de aspecto intersticial difuso en ambos pulmones caracterizado por la presencia de líneas y opacidades irregulares de predominio subpleural, aumento de densidad en “vidrio esmerilado” en estas mismas zonas y bronquiectasias por tracción. Estas alteraciones presentan predominio apicobasal. No se observan áreas de panalización, nódulos ni imágenes de atrapamiento aéreo. Estas alteraciones son homogéneas, presentando un similar estado en todos los cortes observados. Superficies pleurales normales. Grandes vasos de calibre y configuración normal. Ateromatosis aórtica. Corazón de tamaño conservado. Linfonodo mediastínico calcificado. En los cortes abdominales incidentalmente se observa un cálculo vesicular de 2.4 cm.

Impresión:
Hallazgos compatibles con enfermedad pulmonar intersticial difusa cuyas características no son compatibles con UIP. Podría corresponder a una NSIP o una neumonitis por hipersensibilidad crónica.